Informe de TC de tórax

Hallazgos:
Aorta torácica de calibre normal, no se observan aneurismas, flaps de disección ni trombos murales. Pequeñas placas ateromatosas, algunas calcificadas. No se observan defectos de llene sugerentes de trombos en la arteria pulmonar y sus ramas segmentarias. Arteria pulmonar a nivel de la bifurcación de calibre normal. Restantes vasos mediastínicos de trayecto y calibre normal. Como variante anatómica se observa origen bovino de arteria carótida común izquierda. Corazón de tamaño normal. Árbol tráqueo-bronquial principal permeable. Pulmones bien insuflados, sin imágenes de condensación ni nódulos. Bandas atelectasicas bibasales. No se observa derrame pleural. No se observa linfonodos mediastínicos aumentados de tamaño. No se observan lesiones óseas destructivas.

Impresión:
Examen sin evidencias para síndrome aórtico agudo. Ateromatosis aortica.